Informe de TC de tórax

Hallazgos:
Examen técnicamente adecuado, con buena opacificación de la arteria pulmonar y sus ramas. No se observa defectos de llene en el árbol arterial pulmonar compatibles con trombos. Tronco de la arteria pulmonar de 24 mm de diámetro. Corazón aumentado de tamaño, a expensas de ventrículo izquierdo, que presenta dilatación aneurismática de la región apical, que puede ser secuelar isquémica. Relación VD/VI < 1. Calcificación del anillo mitral. Restantes vasos mediastínicos permeables. Ateromatosis aortocoronaria y de vasos supra-aórticos. Algunas placas hipodensas, de aspecto vulnerable en aorta descendente. No se observa linfonodos mediastínicos aumentados de tamaño. Derrame pleural laminar derecho. Árbol traqueo-bronquial principal permeable, con algunas secreciones mucosas adheridas a la pared de la tráquea. Engrosamiento parietal bronquial difuso. No se observa focos de condensación ni nódulos sospechosos. Engrosamiento de los septos interlobulillares basal bilateral, asociado a leve engrosamiento del intersticio axial, de predominio perihiliar. Leve enfisema pulmonar bilateral, de predominio paraseptal, más evidente en lóbulos superiores, con algunas bulas apicales bilaterales de hasta 20 mm. Esqueleto torácico sin evidencia de lesiones traumáticas ni destructivas. Marcapasos en hemitórax anterior izquierdo, con extremos de electrodos en orejuela derecha y pared septal apical del VD. Nódulo suprarrenal izquierdo de aproximadamente 33 mm, con densidad de -28 UH con caracteres de mielolipoma. Pequeño nódulo hipodenso hepático de 9 mm en el segmento IVa. Nódulo hipodenso esplénico de 16 mm, indeterminado.

Impresión:
Examen sin evidencias de tromboembolismo pulmonar. Signos de edema pulmonar. Leve enfisema pulmonar. Dilatación ventricular izquierda. Ateromatosis aortocoronaria.